TC de tórax
Hallazgos: Se logra adecuado contraste a nivel de arteria pulmonar y ramas segmentarias. No se observan defectos de llene sugerentes de trombos. Arteria pulmonar a nivel de la bifurcación de calibre normal. Cámaras cardiacas de tamaño normal, sin desviación de septo y con relación VD/VI menor a 1. Árbol tráqueo-bronquial principal permeable. Grandes vasos mediastínicos de trayecto y calibre normal. Derrame pleural derecho moderado con engrosamiento nodular de la pleura y componente intracisural. condensación de lóbulo inferior y medio, de mayor cuantía que en estudio previo, asociado a engrosamiento de los septos interlobulillares. Nódulos pulmonares derechos de contorno irregular. Adenopatías subcarinal e hiliares derechas de mayor tamaño que en estudio previo. Enfisema del tejido celular subcutáneo de la pared torácica anterior a derecha.
Impresión: Examen sin evidencias de tromboembolismo pulmonar. Alteraciones pleuropulmonares derechas de aspecto neoplásico, que han progresado con respecto a estudio previo.